TC de tórax

Hallazgos:
Árbol traqueo-bronquial principal permeable. Pulmones adecuadamente insuflados, sin imágenes de condensación. Pequeño nódulo calcificado de 2,5 mm en segmento ápicoposterior del LSI de aspecto benigno. No se observa neumotórax ni derrame pleural. Grandes vasos mediastínicos de trayecto y calibre normales. Presenta algunas placas de ateromatosis calcificadas en el arco aórtico. No se observan linfonodos mediastínicos aumentados de tamaño. Corazón de tamaño normal. calcificaciones en arterias coronarias. Leve derrame pericardico. Defecto a nivel de las partes blandas de la linea media en la región dorsolumbar.

Impresión:
Pequeño nódulo calcificado en segmento ápicoposterior del LSI de aspecto benigno. Leve derrame pericárdico Ateromatosis cálcica en arco aórtico y arterias coronarias. Defecto de las partes blandas de la linea media en la región dorsolumbar.